Tomografía computada de tórax
Hallazgos: Examen técnicamente adecuado, con buena opacificación de la arteria pulmonar y sus ramas. No se observan defectos de llene en el árbol arterial pulmonar compatibles con trombos. Tronco de la arteria pulmonar de 28 mm de diámetro. Relación VD/VI < 1. Ambos valores en rango normal. Grandes vasos mediastínicos sin alteraciones. No se observan linfonodos mediastínicos aumentados de tamaño. Corazón aumentado de tamaño. Superficies pleurales y pericardio sin alteraciones. Árbol traqueo-bronquial principal permeable. Pulmones moderadamente insuflados, con patrón de atenuación en mosaico, que puede corresponder a patología de la vía aérea pequeña. En segmento basal posterior derecho se identifica una pequeña opacidad de bordes irregulares, que puede corresponder a un foco de condensación inicial. Esqueleto torácico sin lesiones. Adenopatías abdominales adyacentes a la curvatura menor del estómago que miden hasta 14 mm de diámetro mayor.
Impresión: Examen sin evidencias de tromboembolismo pulmonar. Probable compromiso de vía aérea pequeña, compatible con bronquiolitis. Cardiomegalia. Pequeña opacidad basal posterior derecha, que puede corresponder a un foco de condensación inicial. Adenopatías abdominales adyacentes a la curvatura menor del estómago, de origen indeterminado.